TC de tórax

Hallazgos:
Examen técnicamente adecuado, con buena opacificación de aorta. Raíz aórtica y aorta ascendente de calibre y trayecto conservados. Disección aórtica conocida tratada con endoprótesis, que va desde el arco aórtico proximal hasta la aorta descendente torácica, a nivel de la vena pulmonar inferior izquierda. Desde este nivel, la disección presenta disminución progresiva del tamaño del lumen verdadero comparar con el examen anterior, hasta el colapso de dicho lumen verdadero a nivel del origen de las ramas abdominales principales, en relación a fuga del extremo distal de la prótesis. El diámetro en el lumen de la prótesis de la aorta descendente ha aumentado de 30 a 38 mm. Puente carotídeo-subclavio izquierdo permeable, sin cambios. Trombo suboclusivo en el origen de arteria subclavia izquierda, proximal al puente carótido-subclavio, de mayor magnitud respecto estudio previo. Origen del tronco arterial braquiocefálico y AC común izquierda permeables. Pequeño punto de reentrada en la disección en aorta descendente, a nivel del diafragma. Pequeños pseudoaneurismas en el origen de las ramas intercostales inferiores derechas. Corazón de tamaño normal. Calcificación de arterias coronarias. Tronco de la arteria pulmonar de 25 mm de diámetro. Tráquea y bronquios principales permeables. No se observa imagen de condensación ni nódulos sospechosos. No se identifica linfonodos mediastínicos aumentado de tamaño. Esqueleto torácico sin lesiones traumáticas ni de aspecto agresivo.

Impresión diagnóstica:
Disección aórtica tipo B conocida tratada, con endoprótesis con signos de fuga tipo I distal.